Hallazgos: Árbol traqueo bronquial principal permeable. Diminución de volumen del lóbulo medio, con agrupación de estructuras bronquiales dilatadas. Pequeños nódulos bilaterales por impactación mucosa de bronquios subsegmentarios. Nódulo en vidrio esmerilado de 7 mm adyacente a la cisura oblicua mayor a izquierda (imagen 70). No se observan condensaciones. Corazón de tamaño normal. Vasos mediastínicos de trayecto y calibre conservado. Linfonodos mediastinicos de tamaño normal, algunos calcificados. No se observa adenopatías hiliares.
Impresión: Atelectasia cicatricial del LM. Nódulo en vidrio esmerilado en el pulmón izquierdo. Impactación mucosa de bronquios subsegmentarios